DESCRIPCIÓN DE HALLAZGOS:
Artefactos por movimiento respiratorio. Tráquea y bronquios principales permeables. Posible engrosamiento bronquial parcialmente caracterizable. Atelectasias segmenarias basales posteriores bilaterales, con hipoinsuflaciòn del resto de los segmentos pulmonares inferiores. Resto de lóbulos pulmonares sin condensaciones. Moderado derrame pleural bilateral mayor izquierda, no complicado. cardiomegalia a expensas de las cuatro cámaras. Dispositivo marcapasos con electrodos posicionados en seno coronario y VD. Reemplazo valvular mecánico aórtico y mitral. Pericardio fino. Calcificaciones coronarias. Grandes vasos mediastínicos de trayecto normal. Ateromatosis aórtica y de vasos supraaórticos. El tronco de la arteria pulmonar mide 37 mm. No se identifican linfonodos mediastínicos ni hiliares aumentados de tamaño. Fractura aguda del séptimo arco costal derecho, en su segmento medio, no desplazada. Alambres de esternotomía continuos. Clips quirúrgicos esternales.

IMPRESIÓN DIAGNÓSTICA:
Fractura de un arco costal derecho, aguda. Moderado derrame pleural bilateral mayor a izquierda, con atelectasias basales y fenómenos hipoventilatorios en lóbulos inferiores. Dilatación del tronco de la arteria pulmonar, que puede reflejar hipertensión pulmonar. Cardiomegalia y reemplazo valvular aórtico y mitral. Ateromatosis aortocoronaria.